Hallazgos:
Vía aérea principal permeable. Bronquiolectasias aisladas en el lóbulo inferior izquierdo. Nódulo sólido de 4 mm en el segmento anterior del lóbulo superior izquierdo (imagen 129). No se identifica focos de condensación. Superficies pleurales y pericardio sin alteraciones. Corazón de tamaño normal. Ateromatosis coronaria calcificada. Grandes vasos mediastínicos de calibre y trayecto conservados. Placas marginales calcificadas en el arco aórtico. Adenopatías paratraqueales superiores izquierdas e inferiores bilaterales, subaórticas, paracardíacas derechas e hiliares bilaterales de hasta 11 mm de diámetro menor, asociadas a la presencia de múltiples adenopatías cervicales y axilares bilaterales de hasta 19 mm y en cadenas mamarias internas. Escasos nódulos sólidos bilaterales en el tejido celular subcutáneo de la pared tóracica anterolateral de hasta 10 mm, que impresionan corresponder a adenopatías aisladas. No se identifica lesiones óseas de aspecto agresivo en el esqueleto torácico.

Impresión diagnóstica:
Múltiples adenopatías mediastínicas, axilares y cervicales bilaterales, posiblemente en contexto de trastorno linfoproliferativo. Nódulo pulmonar izquierdo de naturaleza indeterminada. Ateromatosis calcificada aorto-coronaria.